TC de tórax

Hallazgos:
Tráquea y bronquios permeables, de calibre normal. Parénquima pulmonar de estructura conservada, sin focos de condensación ni nódulos mayores de 3 mm. No se observa derrame pleural. Grandes vasos de trayecto y calibre conservado. Corazón de tamaño normal. Pericardio sin alteraciones. Linfonodos hiliares y mediastínicos normales. Esófago de calibre conservado. Moderado neumomediastino. No se observan colecciones ni aumento de densidad del tejido adiposo.

Impresión:
Neumomediastino.